Informe de TC de tórax
Hallazgos: Árbol traqueobronquial principal permeable. No se observa imágenes de condensación ni nódulos sospechosos. Fina banda atelectásica basal izquierda. Corazón de tamaño normal. Superficies pleurales y pericardio sin alteraciones. Grandes vasos mediastínicos sin alteraciones. No se observa adenopatías mediastínicas. No se observa lesiones del esqueleto torácico de aspecto agresivo. Disminución del diámetro anteroposterior del tórax, con Índice de Haller aproximado de 3,55 medido a nivel de la vértebra torácica D9 (4,05 a nivel D10-D11 apófisis xifoides). No se observa angulación esternal significativa.
Impresión: Pectus excavatum, con índice Haller 3,55.